TC de tórax

Hallazgos:
Traqueal de principales permeables. No se observa imágenes de condensación. Atelectasias subsegmentarias en los segmentos apical del lóbulo superior derecho, en segmentos basales del lóbulo inferior derecho, ápico posterior y lingular inferior del lóbulo superior izquierdo y segmentos basales del lóbulo inferior izquierdo. No se observa derrame pleural ni pericárdico. Corazón de tamaño normal. Grandes vasos mediastínicos de trayecto normal. No se observan linfonodos mediastínicos aumentados de tamaño. Espondilosis dorsal. No se observa lesiones óseas destructivas. Pequeña nódulo tiroideo hipodenso derecho de 5 mm.

Impresión:
Atelectasias subsegmentarias. Pequeño nódulo tiroideo.